TC de tórax

Descripción de hallazgos:
Vía aérea principal permeable. No se observan imágenes de condensación. No se observa derrame pleural ni neumotórax. Imagen densa lineal en el vértice pulmonar derecho de aspecto residual. Grandes vasos mediastínicos de trayecto y calibre normales. Corazón de tamaño normal. No se observan linfonodos mediastínicos mayores de 10 mm. Hígado disminuido de tamaño, de contornos nodulares. Vesícula biliar sobredistendida. Aumento de densidad del tejido adiposo omental y del mesenterio. Leve cantidad de líquido peritoneal perihepático y periesplénico. Imagen hipodensa renal derecha de 23 mm, que puede corresponder a quiste.

Impresión diagnóstica:
Signos de daño hepático crónico, asociados a edema del mesenterio, del omento y leve cantidad de líquido peritoneal.